Tomografía computada de tórax

Hallazgos:
Tráquea y bronquios permeables. No se observan focos de condensación. Signos de enfermedad pulmonar intersticial caracterizado por leve reticulado subpleural asociado a escasas imágenes de vidrio esmerilado y bronquioloectasias por tracción. No se observa panalización Superficies pleurales normales, sin derrame. Aorta torácica y arteria pulmonar de calibre conservado. Placas de ateroma calcificadas en la pared aórtica, tronco braquiocefálico derecho y arterias coronarias. Corazón de tamaño normal. No se observan linfonodos mediastínicos o hiliares aumentados de tamaño. Tiroides disminuida volumen. No se observan lesiones óseas.

Impresión diagnóstica:
Enfermedad pulmonar intersticial con algunos elementos de fibrosis secundario a colagenopatía. Aterosclerosis aórtica y coronaria.